Tomografía computada de tórax

Hallazgos:
Vía aérea principal permeable, con secreciones en el lumen de la tráquea y bronquio fuente izquierdo. Leve ascenso del hemidiafragma izquierdo. Opacidades en vidrio esmerilado bilaterales, que impresionan dadas por hipoinsuflación. No se observa nódulos pulmonares sospechosos. Leve derrame pleural derecho, de significativa menor cuantía que en examen previo. Ya no se observa derrame pleural a izquierda. Atelectasias en los lóbulos inferiores, de menor cuantía. Grandes vasos mediastínicos de calibre conservado, con extensas calcificaciones parietales aórticas en troncos supraaórticos. Corazón algo aumentado de tamaño, a expensas de VI. Extensas calcificaciones coronarias. No se observa derrame pericárdico. Linfonodos mediastínicos e hiliares de tamaño normal. Sonda enteral con extremo distal en esófago proximal. Catéter central izquierdo con extremo distal en vena cava superior. Esqueleto torácico sin lesiones infiltrativas.

Impresión:
Leve derrame pleural izquierdo. Atelectasias bibasales. Ateromatosis aortocoronaria y de troncos supraaórticos. Sonda enteral mal posicionada.